Descripción de hallazgos:
Árbol traqueo bronquial principal permeable. Se observan extensas áreas de opacidad en vidrio esmerilado en ambos campos pulmonares, asociado a áreas de atrapamiento aéreo de predominio en lóbulos superiores y segmentos superiores de lóbulos inferiores. Se observan además áreas de retículo intralobulillar en ambos capos pulmonares, con predominio en ambos lóbulos inferiores, asociado a bronquioloectasias por tracción. No se observan signos de panalización. Quistes bilaterales, el mayor de 26 mm en el lóbulo superior izquierdo. No se observa derrame pleural ni neumotorax. Corazón de tamaño aumentado. No se observa derrame pericárdico. Aumento de calibre del tronco de la arteria pulmonar, que mide hasta 34 mm. Como variante anatómica se observa origen de la arteria carótida izquierda desde el tronco braquio cefálico. Algunas placas ateromatosas cálcicas en arco aórtico, aorta descendente, vasos supraaórticos y arterias coronarias. No se observan linfonodos mediastínicos de tamaño aumentado. Fracturas costales bilaterales de aspecto antiguo. Aplastamiento de la 12° vértebra dorsal.

Impresión diagnóstica:
Enfermedad pulmonar difusa con áreas de opacidad en vidrio esmerilado, atrapamiento aéreo y quistes, con signos de fibrosis, lo que pudiera estar en el contexto de una Neumonitis por hipersensibilidad en etapa avanzada. Signos de hipertensión pulmonar. Cadiomegalia. Ateromatosis aórtica y coronaria.